TC de tórax
Hallazgos: Tráquea y árbol bronquial principal permeables. Trazas de enfisema centrolobulillar bilateral. Opacidad nodular en vidrio esmerilado de 5 mm en el segmento ápico posterior del LSI (imagen 44), inespecífica. No se observa otros nódulos pulmonares. No se observan focos de condensación. Bandas atelectásicas en los segmentos basales del LII. Engrosamiento nodular pleural en la cisura mayor derecha de 10 mm. No se observa derrame pleural ni neumotórax. Corazón de tamaño normal, no se observa derrame pericárdico. Grandes vasos mediastínicos de calibre normal. Ateromatosis calcificada aórtica y de troncos supraaórticos. El tronco de la arteria pulmonar mide 22 mm. Adenopatías en cadenas mamarias internas de hasta 6 mm a izquierda y paracardiacas de hasta 8 mm. Linfonodos retrocrurales e intercostales bajos de hasta 6 mm. Pequeñas lesiones líticas de márgenes bien definidos en vértebras cervicales bajas y dorsales altas. Hernia hiatal por deslizamiento, con fondo gástrico ascendido al tórax.
Impresión: Adenopatías en cadenas mamarias internas, paracardíacas, retrocrurales e intercostales bajas, que podrían corresponder a diseminación torácica.- Engrosamiento pleural nodular derecho y pequeñas lesiones osteolíticas vertebrales, inespecíficos. Ateromatosis aórtica. Hernia hiatal. Enfisema pulmonar.